Informe de TC de tórax

Descripción de hallazgos:
Árbol tráqueo-bronquial principal permeable. Secreciones en la traquea y bronquios para el lóbulo inferior izquierdo. Grandes vasos mediastínicos de trayecto y calibre normal. Pulmones bien insuflados. En el segmento posterior del lóbulo superior derecho se observa una opacidad en vidrio esmerilado asociado a nódulos centrolobulillares. Condensación basal posterior izquierda con algunos nódulos adyacentes con morfología de árbol en brote. Derrame pleural bilateral leve mayor a derecha. Nódulos bilaterales adosados a la superficie pleural ubicados en: segmento basal posterior derecho, de 5 mm de diámetro. Segmento lateral del lóbulo medio de 3,5 mm de diámetro. Segmento basal posterior izquierdo de 4,5 mm. Anteromedial del LII de 5 mm No se observa linfonodos mediastínicos aumentados de tamaño. Corazón aumentado de tamaño. Ateromatosis cálcica de arco aórtico, aorta descendente y arterias coronarias. En cortes altos del abdomen se observa colelitiasis.

Impresión:
· Condensación basal posterior izquierda. · Derrame pleural bilateral mayor a derecha. · Nódulos pulmonares bilaterales, de aspecto benigno. · Ateromatosis cálcica aórtica y de arterias coronarias. · Cardiomegalia. · Colelitiasis.